Informe de TC de tórax
Hallazgos: Árbol tráqueo-bronquial principal permeable. Aorta de trayecto y calibre normal, con placas de ateroma calcificadas parietales. Arteria pulmonar de calibre aumentado, mide 33 mm a nivel del tronco. Ateromatosis cálcica de arterias coronarias. Pulmones bien insuflados, sin imágenes de condensación. Múltiples nódulos pulmonares bilaterales distribuidos al azar, que varían entre 3 y 12 mm, el de mayor ubicado en segmento basal posterior del LID. Leve derrame pleural derecho. Linfonodos mediastínicos e hiliares levemente aumentados de tamaño. Corazón de tamaño aumentado. Cambios degenerativos de columna.
Impresión diagnóstica: Múltiples nódulos pulmonares bilaterales compatibles con metástasis. Leve derrame pleural derecho. Ateromatosis aórtica y coronaria.